TC DE TÓRAX
HALLAZGOS: Traquea y bronquios permeables, de calibre normal. No se observan focos de condensación ni nódulos mayores de 5 mm. Superficies pleurales normales, sin derrame. Aorta torácica y arteria pulmonar de calibre conservado. Corazón de tamaño normal. No se observan adenopatías hiliares o mediastínicas. No se observan masas mediastínicas. Restos tímicos normales. Linfonodos axilares bilateral levemente aumentado de tamaño. No se identifican lesiones óseas.
IMPRESIÓN DIAGNÓSTICA: Examen sin evidencias de timoma.